Informe de TC de tórax
Hallazgos: Tráquea y bronquios principales permeables y de calibre normal. No se observan focos de condensación ni nódulos pulmonares. Opacidades basales posteriores de aspecto hipoventilatorio. Grandes vasos de configuración y calibre conservado. Corazón de tamaño normal. No se observan linfonodos hiliares o mediastínicos aumentados de tamaño. En la regiób cardiofrénica del hemitórax derecho, se observa una lesión quística ovalada, bien definida, de 5.4 x 3.1 cm, compatible con un quiste pericárdico. Glándulas suprarrenales normales.
Impresión: Quiste pericárdico basal derecho.